INFORME DE TC DE TÓRAX

HALLAZGOS:
Árbol traqueo bronquial principal permeable. No se observan focos de condensación. Nódulo pulmonar en el segmento lingular de 7 mm (imagen 222), sin cambios significativos con respecto a estudio previo. No han aparecido nuevos nódulos pulmonares. Superficies pleurales sin alteraciones. Corazón de tamaño normal. No se observa derrame pericárdico. Grandes vasos mediastínicos de calibre y trayecto normales. Placas de ateroma calcificadas aórticas y coronarias. No se observa linfonodos mediastínicos aumentados de tamaño. Esqueleto torácico sin lesiones óseas ni infiltrativas evidentes. Lesiones hipodensas hepáticas en los segmentos VII y IV A de hasta 22 mm, sin cambios con respecto a estudio previo.

IMPRESIÓN:
Nódulo pulmonar izquierdo, estable por más de 2 años, compatible con nódulo benigno. Ateromatosis aórtica y de arterias coronarias.